Descripción de hallazgos:
Aorta torácica de trayecto y calibre normal en todos los segmentos evaluados. Medidas de la aorta: Anillo 23 mm. Porción sinusal 30 mm. Unión sino que nodular: 26 mm. Aorta ascendente proximal 28 mm. Aorta descendente: 19 mm. Vasos supraaórticos de calibre y trayecto conservados, sin estenosis significativa. Tronco de la arteria pulmonar de 24 mm de diámetro. Corazón de tamaño normal. No se observan linfonodos mediastínicos aumentados de tamaño. Superficies pleurales y pericardio sin alteraciones. Árbol traqueo-bronquial principal permeable. Escasas secreciones traqueales. Pulmones sin imágenes de condensación. Pequeño nódulo pulmonar de 3 mm en segmento ápicoposterior de lóbulo superior izquierdo (imagen 88). Tenue retículo subpleural en bases pulmonares, inespecífico. Esqueleto torácico sin lesiones infiltrativas ni destructivas evidentes.

Impresión diagnóstica:
Pequeño nódulo pulmonar izquierdo, indeterminado.